HALLAZGOS: Examen técnicamente adecuado, con adecuada opacificación de la arteria pulmonar y sus ramas. No se observan defectos de llene en el árbol arterial pulmonar compatible con trombos. El tronco de la arteria pulmonar mide 23 mm de diámetro. La aorta ascendente mide 29 mm y la aorta descendente mide 20 mm aproximadamente. Cámaras cardiacas de tamaño conservado, con relación ventrículo VD / VI menor a 1. Se observa una gran masa hipodensa a nivel del mediastino medio y posterior, con algunas áreas hipodensas centrales, que impresiona corresponder a un conglomerado de adenopatías con necrosis o degeneración quística, asociado a adenopatías aisladas en el mediastino anterior. Además se observan adenopatías a nivel cervical de predominio derecho, con burbuja aérea probablemente post procedimiento de biopsia. Troncos venosos y vena cava superior se observan comprimidos por la masa. El árbol tráqueo bronquial se encuentra parcialmente estenosado por esta masa, hasta el nivel del bronquio intermedio donde se produce una obstrucción completa de este bronquio, con atelectasia de todo el lóbulo medio y lóbulo inferior derecho. Derrame pleural bilateral laminar a izquierda y moderado a derecha. Leve enfisema. Pequeñas condensación de aspecto atelectásico basal izquierda. Incidentalmente se observa múltiples adenopatías a nivel mesentérico.
IMPRESIÓN: Examen sin evidencias de tromboembolismo pulmonar. Extensa masa mediastínica de aspecto linfoproliferativa, con obstrucción bronquial secundaria asociada a atelectasia del lóbulo medio e inferior derecho. Derrame pleural bilateral mayor a derecha. Enfisema pulmonar.